Hallazgos: Árbol traqueo-bronquial principal permeable. Estabilidad de los pequeños nódulos pulmonares bilaterales conocidos. No han aparecido otros nódulos. Persisten sin cambios las atelectasias lineales de la língula y lóbulo medio. No se identifican focos de condensación. Superficies pleurales y pericardio sin alteraciones. No se observa linfonodos mediastínicos mayores de 10 mm. Pequeños nódulos tiroideos, sin cambios. Ha aparecido hundimiento de la plataforma superior del cuerpo vertebral T11 y una imagen radiolúcida en la esquina posterosuperior izquierda, sugerente de fractura, adecuado alineamiento del muro posterior vertebral.
Impresión diagnóstica: Estabilidad en los pequeños nódulos pulmonares bilaterales. Signos de fractura del cuerpo vertebral T11, no evidente en examen previo.